Tomografía computada de tórax

Hallazgos:
Derrame pleural izquierdo, que respecto a examen previo ha aumentado, ocupando dos terceras partes de este hemitórax. No observo áreas hiperdensas que sugieran componente hemático. El pulmón izquierdo presenta colapso subtotal en relación al derrame. Campo pulmonar derecho bien expandido, con atelectasias planas en lóbulo inferior. La vía aérea central impresiona permeable. Persiste aumento de calibre de la arteria pulmonar y calcificaciones aórticas además de cardiomegalia. Persiste lesión hipodensa infiltrativa espleno renal con compromiso del hemidiafragma izquierdo. Persisten múltiples lesiones líticas óseas vertebrales, y costales.

Impresión:
Control de derrame pleural, el cual muestra aumento respecto al estudio previo, también ha aumentado la atelectasia asociada.